Informe de TC de tórax
Hallazgos: Tráquea y bronquios principales permeables. Engrosamiento parietal bronquial difuso, algunas asociadas a tapones mucosos. Atelectasia cicatricial del lóbulo medio. Bronquiectasias y bronquiolectasias por tracción, asociadas a algunas áreas de panal periféricas, predominantemente en las bases, que se acompañan de focos de condensación. Vidrio esmerilado difuso bilateral, compromete todos los lóbulos. Enfisema paraseptal sustancial de predominio en lóbulos superiores, con bulas de hasta 32 mm de diámetro y enfisema centrolobulillar leve. No se identifica derrame pleural. Pericardio sin alteraciones. Corazón de tamaño conservado. El tronco de la arteria pulmonar mide 31 mm. Aorta de calibre conservado. Ateromatosis parcialmente calcificada aortocoronaria. Adenopatías paratraqueales inferiores, subcarinales e hiliares derechas de hasta 11 mm. Linfonodos hiliares derechos calcificados. Hernia hiatal, con fondo y parte del cuerpo gástrico ascendidos al tórax. Fractura por aplastamiento y esclerosis del cuerpo vertebral de D7, muro posterior alineado. Secuelas de fracturas costales derechas. Leve acuñamiento de L1.
Impresión: Enfermedad pulmonar difusa fibrosante compatible con neumonía intersticial usual (UIP). Vidrio esmerilado difuso bilateral y condensaciones periféricas, que puede corresponder a cuadro inflamatorio sobreagregado o a exacerbación. Enfisema pulmonar. Dilatación del tronco de la arteria pulmonar. Ateromatosis aortocoronaria. Adenopatías mediastínicas e hiliares derechas. Hernia hiatal. Fractura por aplastamiento de D7.